Informe de TC de tórax

Hallazgos:
Árbol tráqueo-bronquial principal permeable. Divertículo traqueal posterolateral derecho. No se observa focos de condensación. Dos nódulos sólidos del segmento lateral del lóbulo medio miden 8 y 7 mm respectivamente, (imagen 162, 178). Nódulos de 5 y 6 mm en lóbulo inferior izquierdo (imagen 188, 212). Los nódulos descritos además de otros de menor tamaño permanecen estables y no han aparecido nuevos nódulos. Superficies pleurales sin alteraciones. Corazón de tamaño normal. Pericardio sin alteraciones. Grandes vasos mediastínicos de trayecto y calibre normal. Calcificación leve del arco aórtico. No se observa linfonodos mediastínicos aumentados de tamaño. Esqueleto óseo sin lesiones infiltrativas. Pequeña hernia hiatal por deslizamiento.

Impresión diagnóstica:
Nódulos pulmonares, sin cambios respecto a estudio previo. Pequeña hernia hiatal. Ateromatosis aórtica.